Descripción de hallazgos: Se identifica colección aérea en mediastino superior que se comunica hacia distal con estomago ascendido y tubulizado, que mide 48 mm de diámetro en el eje coronal y que presenta un tabique. Se mantiene prolapso hacia la cavidad pleural derecha de estomago tubulizado, formando un reservorio. El Hidroneumotórax a derecha ha aumentado, actualmente se encuentra tabicado con engrosamiento y realce de la pared pleural. Con tubo de drenaje que se encuentra en relacion a la cisura mayor y su extremo distal se mantiene en segmento superior del LSD alejado del derrame. Pulmones hipoinsuflados, condensaciones atelectásica basal derecha Árbol tráqueo-bronquial principal permeable. Grandes vasos mediastínicos de trayecto y calibre normal. Arteria pulmonar y ramas principales permeables. Notoria disminución del derrame pleural a izquierda. Pig-tail izquierdo con extremo a la altura del arco aórtico hacia posterior. No se observa linfonodos mediastínicos aumentados de tamaño. Corazón de tamaño normal. Enfisema de pared torácica derecha.
Impresión: Hidroneumotórax tabicado a derecha. Colección aérea sugerente de fistulizacion del estomago ascendido en el mediastino. Ascenso gástrico con prolapso hacia cavidad pleural. Condensaciones atelectásicas basales derecha..